Tomografía computada de tórax

Hallazgos:
Estudio limitado por artefacto movimiento. Tráquea y bronquios principales permeables, de calibre normal. Han aparecido extensos focos en vidrio esmerilado que comprometen todos los lóbulos pulmonares. No se identifican derrame pleural ni neumotórax. Engrosamiento pleural derecho, inespecífico. Adenopatía paratraqueal derecha de 11 mm. Corazón de tamaño normal. Sin derrame pericárdico. Algunas calcificaciones en vasos coronarios Grandes vasos mediastínicos de trayecto y calibre normal. Ateromatosis calcificada en aorta y vasos supraaórticos Esqueleto torácico sin lesiones. Cambios degenerativos de columna vertebral. Catéter venoso central yugular derecho con extremo distal en aurícula derecha. En el lóbulo tiroideo izquierdo persisten los nódulos hipodensos con calcificaciones periféricas, sin cambios significativos.

Impresión:
Hallazgos descritos son altamente sugerentes de neumonía por covid-19. Adenopatía paratraqueal derecha. Resto sin modificaciones significativas.